HALLAZGOS:
Vía aérea central permeable. Múltiples focos de vidrio esmerilado y menor medida de condensación en todos los lóbulos pulmonares de predominio peribroncovascular y periférico, algunos con patrón perilobulillar. Engrosamiento septal liso leve. Algunas bandas atelectásicas en ambos lóbulos superiores e inferiores. No identifico enfisema pulmonar. Nódulo sólido con patrón de calcificación benigna lóbulo superior e izquierdo (imagen 106). No identifico derrame pleural ni neumotórax. Corazón aumentado de tamaño de forma global. Infiltración adiposa difusa del epicardio. Leve derrame pericárdico. Grandes vasos mediastínicos de trayecto normal. Dilatación del tronco arteria pulmonar hasta 41 mm. Ateromatosis calcificada de la aorta. No identifico lesiones de aspecto agresivo en el esqueleto torácico. Exostosis ósea del segundo arco costal anterior derecho, posiblemente un osteocondroma. Cambios degenerativos de la columna dorsal.

IMPRESIÓN DIAGNÓSTICA:
Neumonía multifocal con patrón sugerente de COVID-19. Cardiomegalia global con infiltración adiposa difusa del epicardio. Dilatación del tronco de la arteria pulmonar como signo de hipertensión pulmonar. Ateromatosis calcificada de la aorta.